Tomografía computada de tórax
Descripción de hallazgos: Vía aérea central permeable. Tapones mucosos en bronquios segmentarios y subsegmentarios del pulmón derecho, especialmente en lóbulos superior y medio. Focos de condensación y en vidrio esmerilado peribroncovasculares en el lóbulo superior derecho, lóbulo medio y en menor medida en el lóbulo inferior derecho. No se identifica nódulos pulmonares de carácter sospechoso. Leve enfisema pulmonar centroacinar. Atelectasias en banda de aspecto crónico en lóbulo medio y língula. El parénquima pulmonar presenta disminución de densidad y del número estructuras vasculares. No se observa derrame pleural. Superficie pleural lisa. Grandes vasos mediastínicos permeables. Dilatación de la aorta ascendente, mide 43 mm. Tronco de la arteria pulmonar de calibre normal, sin trombos en sus ramas principales. Placas de ateroma calcificadas parietales aórticas. No se observa dilatación de arterias bronquiales. Origen de los troncos supraaórticos, tronco celíaco, arteria mesentérica superior y arterias renales permeables, elongados. Corazón de tamaño normal, no se observa derrame pericárdico. No se observa adenopatías mediastínicas. Esqueleto torácico sin lesiones destructivas. Cambios degenerativos vertebrales multisegmentarios. Acuñamiento de T11.
Impresión diagnóstica: Compromiso alveolar derecho, posiblemente de origen inflamatorio infeccioso. Dilatación de aorta ascendente. Ateromatosis aórtica. Leve enfisema pulmonar y signos de enfermedad de la vía aérea pequeña. Acuñamiento vertebral dorsal inferior.